Tomografía computada de tórax
Descripción de hallazgos: Árbol tráqueo-bronquial principal permeable. Bronquio traqueal derecho. Grandes vasos mediastínicos de trayecto y calibre normal. Pulmones bien insuflados, sin sombras de condensación Nódulo de 5 mm en segmento apical del LS , y nódulo de 3 mm en segmento medial del lóbulo medio. Área de pulmon hipodenso, con pequeñas bronquiectasias y dos nódulos no calcificados de 4 y 6 mm en segmento anterior del lóbulo superior derecho, asociado a dos pequeños nódulos calcificados, de aspecto residual. Granuloma calcificado de 10 mm en segmento anterior del lóbulo superior derecho. No se observa derrame pleural. No se observa linfonodos mediastínicos mayores de 10 mm. Corazón de tamaño normal.
Impresión: Dos pequeños nódulos de aspecto tomográfico indeterminado. Lesiones de aspecto residual en lóbulo superior derecho. Bronquio traqueal derecho.